Informe de TC de tórax
Hallazgos: Árbol traqueobronquial principal permeable. No se observan imágenes de condensación. Pequeños nódulos pulmonares bilaterales menores de 4 mm. No se observa derrame pleural ni neumotórax. Grandes vasos mediastínicos de calibre conservado. Múltiples placas de ateroma parietales mixtas aórticas, de superficie irregular, destacando una placa hipodensa irregular que protruye al lumen en aorta descendente torácica distal. Corazón de tamaño conservado. Calcificaciones en arterias coronarias. Signos de revascularización miocárdica. Linfonodos mediastínicos de tamaño normal. Nódulos hipodensos tiroideos bilaterales de hasta 10 mm. Alambres de esternotomía continuos. Colelitiasis. Pequeñas imágenes hipodensas renales izquierdas, posiblemente quistes.
Impresión: Pequeños nódulos pulmonares bilaterales de carácter inespecífico. Ateromatosis mixta aórtica, con placas de aspecto vulnerable en aorta descendente. Ateromatosis coronaria. Colelitiasis.